Tomografía computada de tórax
Descripción de hallazgos: Artefacto de movimiento respiratorio, que degrada la calidad de la imagen. Vía aérea principal permeable. Algunas secreciones en el lumen de la traquea y bronquio fuente derecho. Leve engrosamiento bilateral de las paredes bronquiales. Focos de relleno alveolar periféricos y atelectasia en los lóbulos inferiores. Nódulo pulmonar sólido lobulado de 15 mm en el segmento basal antero-medial del lóbulo inferior izquierdo, que contacta la cisura. No se observa derrame pleural. Grandes vasos mediastínicos de trayecto y calibre conservados, con algunas placas de ateroma parietales aórticas y en troncos supraaórticos. Corazón de tamaño conservado. Calcificaciones en plano valvular mitral. Linfonodos mediastínicos subaórticos y subcarinales de hasta 18 mm. Sonda enteral con extremo en estómago. Fracturas costales anteriores derechas de aspecto antiguo.
Impresión: Focos de condensación y atelectasia bibasales. Opacidad nodular de lóbulo inferior izquierdo de naturaleza indeterminada. Linfonodos mediastínicos aumentados de tamaño. Ateromatosis cálcica aórtica y de troncos supraaórticos.